Hallazgos:
Tráquea y bronquios permeables, de calibre conservado. Atelectasia parcial y banda atelectásica en el lóbulo medio. Bandas atelectásicas en la língula. No se observan focos de condensación ni nódulos mayores de 3 mm. No se observa derrame pleural. Grandes vasos del mediastino de trayecto y calibre conservado. Placa de calcio en la pared aórtica. Corazón de tamaño normal. Pericardio sin alteraciones. Linfonodos hiliares y mediastínicos de tamaño normal. No se observan adenopatías supraclaviculares o axilares. Aumento de tamaño del lóbulo tiroídeo izquierdo. No se observan lesiones óseas destructivas.

Impresión:
Atelectasia parcial del lóbulo medio y bandas atelectásicas en la língula. Arterio-esclerosis aórtica. Aumento de volumen tiroídeo izquierdo.